Tomografía computada de tórax

Hallazgos:
Tráquea y bronquios principales permeables, se advierte un engrosamiento difuso de las paredes de la tráquea distal y ambos bronquios principales. El bronquio para el lóbulo medio se encuentra ocluído, existiendo en la región central de este lóbulo una región hipodensa tumefacta, y con pequeñas calcificaciones, con atelectasia post obstructiva y broncograma mucoso del lóbulo correspondiente. Hay múltiples nódulos pulmonares distribuidos en el campo pulmonar derecho, los de mayor tamaño corresponden a nódulos espiculados de 14 mm. en el segmento anterior del lóbulo superior, y 20 mm. en segmento lateral del lóbulo inferior derecho. Engrosamiento difuso de los septos interlobulillares a derecha. Derrame pleural derecho de moderada cuantía, con realce lineal de las hojas pleurales. Adenopatías mediastínicas subcarinales, y paratraqueal inferior derecha, de hasta 12 mm. de diámetro menor. Adenopatía en hilio pulmonar izquierdo de 10 mm. Aorta torácica elongada tortuosa y con ateroma parcialmente calcificado con placas de superficie regular, una de ellas de contorno polipoídeo en el arco proximal, mide 6 mm. Corazón moderadamente aumentado de tamaño. Esófago torácico moderadamente dilatado. No observo lesiones óseas sospechosas. Las imágenes del derrame superior muestran una imagen quística del cuerpo del páncreas, de 11 mm. y algunas calcificaciones pancreáticas. Bronquiectasia cilíndrica del lóbulo medio con impactación mucosa.

Impresión:
La lesión descrita en la región central del lóbulo medio, asociada al engrosamiento difuso de la tráquea distal y los bronquios, y las adenopatías mediastínicas y los nódulos pulmonares espiculados descritos sugieren como primera posibilidad diagnóstica una neoplasia broncogénica obstructiva diseminada. Derrame pleural derecho. Ateromatosis aorto-coronaria. Hallazgos sugerentes de un trastorno motor esofágico.